TOMOGRAFÍA COMPUTADA DE TÓRAX
HALLAZGOS: Examen limitado por artefacto de movimiento. Tráquea y bronquios principales permeables, con engrosamiento de las paredes bronquiales en forma difusa. Tubo traqueal a 44mm de la carina. Focos de condensación en los segmentos basales del lóbulo inferior derecho y en los segmentos basal posterior y lateral del lóbulo inferior izquierdo. Moderado a severo enfisema centrolobulillar y paraseptal, mayor en lóbulos superiores, sin ambios significativos en comparación a examen previo. Superficies pleurales y pericardio sin alteraciones. Corazón de tamaño normal. Dilatación del tronco de la arteria pulmonar, mide 32 mm, sin cambios respecto a examen previo. Restantes grandes vasos mediastínicos de trayecto y calibre normales. No se observan linfonodos mediastínicos aumentados de tamaño. Fracturas antiguas del 7° al 9° arcos costales posteriores derechos.
IMPRESIÓN: Focos de condensación en ambos lóbulos inferiores. Enfisema pulmonar. Dilatación del tronco de la arteria pulmonar, sin cambios. Fracturas costales derechas de aspecto antiguo.